TC de tórax
Hallazgos: Tráquea y bronquios principales permeables. Estructuras vasculares mediastínicas de trayecto y calibre normales. Catéter de quimioterapia con su extremo distal en vena cava superior. No se observa linfonodos mediastínicos aumentados de tamaño. Nódulo sólido del lóbulo inferior derecho (imagen 167), de 3,5 mm diámetro, sin cambios. Nódulo sólido de 4 mm de diámetro en el segmento anterior de lóbulo superior derecho (imagen 218). Este no era visible en examen de julio 2016 y en examen de Noviembre 2016 media 2 mm. Corazón de tamaño normal. Pericardio fino.
Impresión: Aumento de tamaño de nódulo sólido de lóbulo superior derecho, posiblemente lesión secundaria. Nódulo sólido del lóbulo inferior derecho, estable en tamaño.